Informe de TC de tórax
Descripción de hallazgos: Tráquea y bronquios principales permeables, de calibre normales. Con respecto a estudio previo se han resuelto los focos de condensación del LSI y ambos lóbulos inferiores, con finas opacidades lineales residuales. Pequeño foco de bronquiolitis del LSD. Bronquiectasias cilíndricas en LM y língula asociadas a disminución de volumen, probablemente residual. Las adenopatías del mediastino han disminuido significativamente de tamaño, actualmente corresponden a linfonodos de tamaño normal. No se demostró derrame pleural, fina calcificaciones pleurales en región basal posterior bilateral. Ateroma parcialmente calcificado del arco aórtico y aorta descendente. Las imágenes de abdomen superior muestran múltiples quistes renales.
Impresión diagnóstica: Resolución de múltiples focos de relleno alveolar y adenopatías mediastínicas. Pequeño foco de bronquiolitis de LSD. Bronquiectasias cilíndricas del LM y língula, probablemente residuales. Ateroma de aorta torácica.